TC de tórax

Hallazgos:
Tráquea y bronquios principales permeables. Pulmones bien insuflados de volumen y arquitectura normal, ambos campos presentan múltiples focos nodulares de relleno alveolar de distribución periférica, los de mayor tamaño en lóbulo inferior derecho, de 22 mm y en lóbulo inferior izquierdo de 25 mm, no presentan cavitación. No observo signos de linfangitis carcinomatosa. Superficies pleurales normales, derrame pleural izquierdo laminar. Pericardio fino y sin derrame. No se demostró adenopatías mediastínicas. Aorta torácica, arteria pulmonar de calibre normales, en la estructura ósea no se demostró lesiones destructivas.

Impresión:
Múltiples focos nodulares de relleno alveolar, plantean como primera posibilidad lesiones de naturaleza inflamatorio - Infecciosa, de acuerdo a valoración clínica eventualmente controlar evolución con tomografía computada.